TC DE TÓRAX
HALLAZGOS: Árbol tráqueo bronquial principal permeable. No se observa imágenes de condensación ni nódulos de carácter sospechoso. Superficies pleurales y pericardio sin alteraciones. Corazón de tamaño normal. Grandes vasos mediastínicos permeables, de trayecto y calibre normales. Tronco de la arteria pulmonar de 20 mm de diámetro. No se observa linfonodos mediastínicos de tamaño aumentado. Esqueleto torácico sin lesiones destructivas evidentes.
IMPRESIÓN: Examen sin hallazgos de significado patológico.